Tomografía computada de tórax

Hallazgos:
Leve dilatación de la aorta descendente, mide hasta 33 x 31 mm. Resto de los segmentos de calibre y trayecto conservados. No se observa engrosamientos parietales, flap disección ni hematoma intramural. Ateromatosis de la aorta con placas calcificadas y no calcificadas en aorta descendente. Tronco de la arteria pulmonar de 26 mm de diámetro. Corazón de tamaño normal. Ateromatosis cálcica de arterias coronarias. Linfonodos mediastínicos de tamaño normal. Superficies pleurales y pericardio sin alteraciones. Árbol traqueo-bronquial principal permeable. Pulmones sin imágenes de condensación ni nódulos sospechosos. moderado enfisema centrolobulillar y paraseptal de predominio lóbulos superiores. Esqueleto torácico sin lesiones. Hernias diafragmáticas posteriores, con contenido adiposo. Tiroides aumentada de tamaño, de densidad heterogénea, multinodular, con masa hipodensa, con pequeña área de densidad cálcica dependiente del lóbulo derecho con extensión al mediastino superior que mide 60 x 50 mm. Colelitiasis.

Impresión:
Examen sin evidencia de síndrome aórtico agudo. Leve dilatación de la aorta descendente. Bocio multinodular con masa hipodensa en el lóbulo derecho, con extensión intratorácica. Moderado enfisema pulmonar. Ateromatosis aortocoronaria. Colelitiasis.